TC de tórax

Hallazgos:
En el territorio vascular pulmonar se observan defectos de llene segmentarios que comprometen el lóbulo superior derecho, lóbulo inferior derecho y lóbulo inferior izquierdo. Uno de los tronco cabalga en la bifurcación de la arteria para el lóbulo medio y lóbulo inferior derecho, y otro obstruye parcialmente la arteria para el lóbulo inferior izquierdo. El tronco de la arteria pulmonar mide 2.9 cm. La relación VD/VI es menor de 1. Moderado derrame pleural bilateral, asociado a condensación de lóbulos inferiores, que en parte deben corresponder a atelectasia y también hemorragia y/o infarto, especialmente una condensación ubicada en el lóbulo inferior izquierdo, con morfología en cuña y con amplia base pleural. No se observan nódulos ni masas pulmonares. Aorta de configuración y calibre normal. Ateromatosis. No se observa derrame pericárdico. Linfonodos hiliares y mediastínicos de tamaño normal.

Impresión diagnóstica:
Hallazgos compatibles con tromboembolismo pulmonar. No se observan signos de sobrecarga ventricular derecha. Condensación en los lóbulos inferiores con aspecto de atelectasia e infarto. Moderado derrame pleural bilateral.